Tomografía computada de tórax

Descripción de hallazgos:
Tubo endotraqueal con su extremo distal en bronquio intermediario. Línea venosa con su extremo distal en aurícula derecha. Neumotórax bilateral mayor a derecha. Signos de enfisema intersticial en ambos pulmones lo que puede traducir barotrauma. Neumomediastino. Foco de condensación en ambos lóbulos inferiores. Focos parcheados en el LSI. Corazón de tamaño normal. Extenso enfisema de partes blandas en pared torácica.